TC de tórax
Hallazgos: Árbol traqueo-bronquial principal permeable. Pulmones adecuadamente insuflados, sin imágenes de condensación, opacidades en vidrio esmerilado ni nódulos sospechosos. Superficies pleurales y pericardio sin alteraciones. Corazón de tamaño normal. Calcificaciones coronarias. El tronco de la arteria pulmonar mide 42 mm, mayor que en estudio previo. El resto de los grandes vasos mediastínicos son de trayecto y calibre normales. Leve ateromatosis aórtica. No se observan linfonodos mediastínicos aumentados de tamaño. Esqueleto torácico sin lesiones de aspecto agresivo. Esteatosis hepática.
Impresión: Examen sin evidencia de neumonía. Dilatación del tronco de la arteria pulmonar, que puede estar en el contexto de hipertensión arterial, de mayor calibre que en estudio respecto a estudio previo. Leve ateromatosis aortocoronaria.